Hallazgos: Artefacto de movimiento respiratorio y cardíaco, que degrada la calidad del estudio. Adecuado contraste arteria pulmonar y sus ramas principales. Dilatación y defectos de llene centrales en las ramas para el segmento lingular inferior y ramas segmentarias basales del lóbulo inferior izquierdo, con extensión a ramas subsegmentarias, compatibles con trombos. Tronco de la arteria pulmonar de calibre normal, mide 22 mm. Cámaras cardíacas de tamaño normal, con una relación VD/VI menor de 1. No se observa derrame pericárdico. Aorta torácica de calibre normal, con placas de ateroma parcialmente calcificadas parietales. Derrame pleural derecho moderado y laminar a izquierda. Tráquea y bronquios fuentes permeables. Atelectasia del lóbulo medio, con amputación de bronquios segmentarios de dicho lóbulo y escasa representación de sus estructuras vasculares. Extensas opacidades de relleno alveolar de distribución en parche mal definidas, con áreas de vidrio esmerilado bilaterales, de distribución peribroncovascular y predominio a derecha. En el lóbulo inferior derecho el relleno alveolar adopta configuración nodular, con imágenes de hasta 23 mm. Opacidad de densidad heterogénea y base pleural en el segmento basal anteromedial del lóbulo inferior izquierdo, con imágenes aéreas en su interior. Engrosamiento septal liso y del intersticio axial del lóbulo superior izquierdo y de los lóbulos inferiores, mayor a izquierda. Vidrio esmerilado en el lóbulo superior derecho. No se observa neumotórax. Linfonodos cervicales inferiores, y mediastínicos prevasculares, paratraqueales superiores derechos e inferiores bilaterales, subcarinales e hiliares bilaterales aumentados de tamaño, confluentes, de hasta 14 mm en el eje menor. Esqueleto torácico sin lesiones destructivas.
Impresión: Tromboembolismo pulmonar segmentario y subsegmentario izquierdo de aspecto agudo sin signos de sobrecarga ventricular derecha. Opacidad de base pleural en el lóbulo inferior izquierdo compatible con infarto - hemorragia pulmonar. Compromiso alveolar multifocal bilateral según lo descrito. Derrame pleural derecho moderado. Compromiso intersticial de los lóbulos inferiores, que puede decir traducir edema o linfangitis carcinomatosa. Atelectasia del lóbulo medio. No es posible delimitar lesión neoplásica en este estudio angiográfico pulmonar. Adenopatías cervicales inferiores, hiliares y mediastínicas bilaterales. Ateromatosis aórtica.